Tomografía computada de tórax
Hallazgos: Tráquea y grandes bronquios permeables, de calibre normal. Parénquima pulmonar bien insuflados, no observo nódulos sospechosos. Corazón y vasos del mediastino de calibre y trayecto normal. No se demostró adenopatías mediastínicas. Superficies pleurales, pericardio sin alteraciones.
Impresión: Sin evidencia de diseminación torácica.